Hallazgos: Se logra adecuado contraste a nivel de arteria pulmonar y sus ramas segmentarias. No se identifican defectos de llene endoluminales compatibles con trombos. Arteria pulmonar de calibre normal, mide hasta 24 mm de diámetro máximo. La relación ventrículo derecho - ventrículo izquierdo es menor a 1 y no se observa desviación del tabique interventricular hacia la izquierda. Aorta torácica, troncos arteriales supra aórticos y arteria pulmonar de calibre normales y permeables. Corazón de tamaño normal, sin derrame pericardico. Árbol tráqueo-bronquial principal de calibre normal y permeable. Pulmones bien insuflados, sin condensación. Se identifican nódulos: Cisura mayor izquierda 3 mm Língula 7 mm Segmento superior del LID 3 mm Cisura mayor derecha 3 mm Cisura mayor derecha 4 mm No hay derrame pleural ni neumotórax. Múltiples linfonodos mediastínicos de hasta 12 mm. Adenopatía en el ligamento gastrohepático de 8 mm. En mediastino anterior, se identifica masa ovalada hipodensa, de estructura homogénea, bien definida, sin calcificaciones, que mide 26 x 23 x 53 mm en los ejes transverso, anteroposterior y longitudinal.
Impresión: Examen negativo para tromboembolismo pulmonar actual. Masa en mediastino anterior que por sus características radiológica podría corresponder a un timoma. Adenopatías del ligamento gastrohepático que se sugiere estudiar en forma dirigida. Nódulos pulmonares de naturaleza indeterminada.